Descripción de hallazgos:
Árbol tráqueo-bronquial principal permeable. Grandes vasos mediastínicos de trayecto y calibre normal con placas ateromatosas. Moderado hidroneumotórax derecho, con severo colapso del lobulo inferior derecho. Lobulo izquierdo adecuadamente insuflado. Se identifican múltiples calcificaciones parenquimatosas de aspecto residual en forma bilateral, tanto apicales como en lobulos inferiores. No se observa linfonodos mediastínicos aumentados de tamaño. Corazón de tamaño normal. Cicatrices renales y quiste simple renal izquierdo de 49 mm.

Impresión:
Moderado hidroneumotórax derecho Ateromatosis aortica.